Informe de TC de tórax

Hallazgos:
Árbol tráqueo-bronquial principal permeable. Impactación mucosa de bronquio subsegmentario en el segmento superior del lobulo inferior derecho. Grandes vasos mediastínicos de trayecto y calibre normal. Pulmones bien insuflados, sin sombras de condensación ni nódulos. No se observa derrame pleural. No se observa linfonodos mediastínicos aumentados de tamaño. Corazón de tamaño normal. Cateter de quimioterapia con su extremo distal en vena cava superior.

Impresión diagnóstica:
Examen sin hallazgos patológicos significativos